Tomografía computada de tórax
Antecedentes clínicos: Síndrome paraneoplásico.
Hallazgos: Tráquea y bronquios permeables. No se observan focos de condensación o nódulos mayores de 4 mm. Granuloma calcificado basal derecho. Superficies pleurales normales. Aorta torácica y arteria pulmonar de calibre conservado. Algunas placas de ateroma en la pared aórtica y arterias coronarias. Corazón de tamaño normal. Linfonodos hiliares y mediastínicos normales. Esófago levemente distendido con contenido aéreo y pared de grosor conservado. Estructura ósea sin lesiones destructivas o infiltrativas.
Impresión: Examen sin hallazgos sugerentes de enfermedad neoplásica en el tórax. Aterosclerosis aórtica y coronaria.